INFORME DE TC DE TÓRAX

DESCRIPCIÓN DE HALLAZGOS:
Adecuado contraste del tronco de la arteria pulmonar hasta ramas segmentarias, sin imágenes endoluminales sugerentes de trombos. Tronco de la arteria pulmonar de calibre normal (mide 28 mm diámetro transverso). Aorta y vasos supraoórticos de calibre conservado y permeables. Corazón aumentado de tamaño en forma difusa, con un índice VD/VI menor a 1. No se observa derrame pericárdico. Parénquima pulmonar de adecuada transparencia, sin masas ni condensaciones. No se observa derrame pleural ni neumotórax.

IMPRESIÓN DIAGNÓSTICA:
Examen negativo para tromboembolismo pulmonar.